INFORME DE TC DE TÓRAX
DESCRIPCIÓN DE HALLAZGOS: Árbol tráqueo-bronquial principal permeable. Grandes vasos mediastínicos de trayecto y calibre normal. Pulmones bien insuflados, sin imágenes de condensación. Nódulo calcificado en segmento apical del lóbulo superior derecho de 2 mm y en segmento lateral basal del lóbulo inferior derecho. No se observa derrame pleural. No se observa linfonodos mediastínicos aumentados de tamaño. Corazón de tamaño normal. Esófago dilatado con contenido liquido.
IMPRESIÓN: Pequeños nódulos calcificados de naturaleza benigna. Dilatación esofágica.